TC de tórax

Descripción de hallazgos:
Tráquea y bronquios principales permeables, aumentados de calibre. Persisten los signos de enfermedad pulmonar intersticial, de similares características, cuantía y extensión. En el lóbulo superior izquierdo se observa bulas apicales e intracisurales y un pequeño neumotórax laminar anterior encapsulado, este último de leve menor cuantía. No se observa imágenes de condensación sobreagregadas ni nódulos sospechosos. Derrame pleural leve izquierdo. Corazón de tamaño normal. Calcificaciones en válvula aórtica. Leve cantidad de líquido pericárdico. Dilatación de la raíz y aorta torácica ascendente, con calcificaciones parietales. Arterias coronarias con placas de ateroma calcificadas. Dilatación del tronco de la arteria pulmonar mide 33 mm. No se observa linfonodos mediastínicos o hiliares aumentados de tamaño. Mínimo neumomediastino. Esqueleto torácico sin lesiones de aspecto agresivo.

Impresión:
Enfermedad pulmonar intersticial fibrosa estable, con mayor probabilidad corresponde a una neumonía intersticial usual, con focos fibrosos superiores que son sospechosos de una fibroelastosis pleuropulmonar concurrente. Dilatación aneurismática de la raíz aórtica y aorta ascendente. Ateromatosis aórtica y de vasos coronarios. Bulas apicales derechas, neumotórax laminar derecho encapsulado y discreto neumomediastino.